Tomografía computada de tórax
Descripción de hallazgos: Árbol traqueobronquial permeable. Pulmones sin imágenes de condensación. Nódulos calcificados pequeños bilaterales, benignos. Atelectasias en ambas bases pulmonares. Superficies pleurales y pericardio sin alteraciones. Grandes vasos mediastínicos de calibre conservado. Calcificaciones en el arco aórtico y placas no calcificadas en aorta descendente. Corazón de tamaño aumentado por dilatación de la aurícula izquierda. No se observa linfonodos mediastínicos mayores de 10 mm. Nódulos heterogéneos tiroideos bilaterales. No se observa lesiones óseas destructivas en el esqueleto torácico.
Impresión diagnóstica: Sin evidencias de diseminación torácica. Nódulos tiroideos. Dilatación de la aurícula izquierda. Ateromatosis aórtica.